Informe de TC de tórax

Descripción de hallazgos:
Examen técnicamente adecuado, con buena opacificación de la arteria pulmonar y sus ramas. Se observa un pequeño defecto de llene en el segmento anterior del LSI, compatible con trombo, que se extiende hacia el aspecto lateral a través de una pequeña rama subsegmentaria. Tronco de la arteria pulmonar de 28 mm de diámetro. Cámaras cardiacas de tamaño conservado, con relación VD/VI < 1. Grandes vasos mediastínicos sin alteraciones. Se observan adenopatías mediastínicas que miden hasta 17 mm de diámetro mayor. Cambios postquirúrgicos del pulmón derecho, son signos de lobectomía media, con clips quirúrgicos a nivel del hilio. Se identifica leve a moderado neumotórax con presencia de un tubo de drenaje, cuyo extremo distal se ubica en el aspecto medial del ápice pulmonar, con extremo endoluminal ocupado por material líquido. Mínimo engrosamiento pleural, de aspecto inflamatorio. Árbol traqueo-bronquial principal permeable, con mínima cantidad de secreción mucosa en la pared posterior del tercio medio de la traquea. Esqueleto torácico sin lesiones.

Impresión:
Pequeño tromboembolismo pulmonar que compromete la rama del segmento anterior del LSI, extendiéndose a lateral a través de una rama subsegmentaria. No se observa signos de hipertensión pulmonar ni sobrecarga ventrícular derecha. Cambios postquirúrgicos de lobectomía media, con cambios inflamatorios pleurales e hiliares esperables. Adenopatías mediastínicas.